INFORME DE TC DE TÓRAX
HALLAZGOS: Árbol tráqueo-bronquial principal permeable. Grandes vasos mediastínicos de trayecto y calibre normal. Derrame pleural derecho que posee una densidad de 12 UH. con algunos contornos convexos que pueden indicar incipientes signos de loculación. Condensación ipsilateral basal derecha asociada al derrame. No se observa linfonodos mediastínicos aumentados de tamaño. Corazón de tamaño normal.
IMPRESIÓN: Derrame pleural derecho moderado. Condensación-atelectasia basal derecha asociada al derrame